INFORME DE TC DE TÓRAX
HALLAZGOS: Tubo traqueal bien posicionado. Tráquea y bronquios principales se ven permeables. Pulmones poco insuflados, presentando extensos focos de condensación en segmentos basales de ambos lóbulos inferiores y segmento posterior de lóbulos superiores. Derrame pleural laminar bilateral. No observo derrame pericárdico. Silueta cardíaca de tamaño aumentado, calcificación severa de las arterias coronarias. Calcificación severa del arco aórtico. No observo adenopatías mediastínicas, ganglio calcificado subcarinal, y en hilio pulmonar derecho en contexto de enfermedad granulomatosa antigua. Esófago torácico dilatado, con contenido líquido, y una sonda en su interior. Vía venosa yugular derecha con extremo distal en vena cava superior.
IMPRESIÓN DIAGNÓSTICA: Extensos focos de consolidación bilaterales que por su distribución plantean etiología aspirativa. Esófago torácico dilatado y con contenido líquido, lo que sugiere un trastorno motor. Derrame pleural laminar. Ateromatosis cálcica aortocoronaria.